TC de tórax
Hallazgos: Árbol tráqueo-bronquial principal permeable. Ascenso diafragmático derecho. Grandes vasos mediastínicos de trayecto y calibre normal. Calcificaciones parietales en aorta descendente y en el cayado. No se observa linfonodos mediastínicos aumentados de tamaño. Pulmón derecho desplazado por ascenso diafragmático, con opacidades en banda y disminución de volumen de segmentos basales del lóbulo inferior. Pulmón izquierdo con adecuada insuflación. No se observan sombras de condensación. Nódulo pulmonar de 3mm en lóbulo superior izquierdo. No se observa derrame pleural. Corazón de tamaño normal, con calcificaciones en arterias coronarias. Esqueleto torácico sin alteraciones.
Impresión: Ascenso diafragmático derecho que pudiese corresponder a una parálisis frénica. Atelectasias subsegmentarias basales del lóbulo inferior derecho. Nódulo pulmonar en lóbulo superior izquierdo de aspecto indeterminado.